Hallazgos:
Árbol traqueo-bronquial principal permeable. Pulmones hipo-insuflados. La masa neoplásica del segmento posterior del LSD, se observa de similar tamaño respecto examen previo, actualmente mide 31 x 31 mm, se asocia a moderado engrosamiento intersticial periférico y axial de aspecto nodular de predominio en LSD, de mayor cuantía respecto a estudio anterior. Nódulos sólidos bilaterales de distribución periférica de predominio de lóbulos superiores con aspecto de implante secundarios, algunos de ellos no visualizados en examen previo. Focos de opacidad cuneiforme en la periferia del LM, asociado a bandas atelectásicas bilaterales. Enfisema pulmonar sin cambios. Derrame pleural bilateral, moderado a derecha y laminar a izquierda, no visible en examen previo. Moderado derrame pericardico. Corazón de tamaño normal. Adenopatías prevasculares, paratraqueales derechas, subcarinales, paracardiacas, hiliares derechas y retroperitoneales de mayor tamaño y número respecto a estudio previo. Adenopatía supraclavicular derecha de centro necrótico de menor tamaño, mide actualmente hasta 22 mm. Esqueleto torácico sin lesiones traumáticas ni infiltrativas evidentes. Catéter de QMT con lumen distal en la vena innominada. Leve cantidad de líquido peri-hepático. Resto sin cambios significativos.

Impresión:
Masa neoplásica en el LSD asociada a signos de linfangitis carcinomatosa e implantes secundarios bilaterales de mayor cuantía que en examen previo. Adenopatías mediastínicas y retroperitoneales de mayor tamaño y número respecto a estudio previo. Opacidad cuneiforme en el LM que puede tener un origen neoplásico o infeccioso-inflamatorio, no visible en examen previo. Derrame pleural bilateral, moderado a derecha y laminar a izquierda, no visible en examen previo. Moderado derrame pericárdico y leve cantidad de liquido peri-hepático, no visible en examen previo.